DESCRIPCIÓN DE HALLAZGOS:
Árbol traqueo-bronquial principal permeable. Pulmones sin imágenes de condensación ni nódulos sospechosos. Pequeña atelectasia subsegmentaria en língula inferior. Superficies pleurales y pericardio sin alteraciones. Corazón de tamaño conservado. Severa enfermedad ateromatosa de las arterias coronarias. La aorta impresiona de calibre conservado, con leve elongación de su porción descendente. No se aprecian placas ateromatosas en relación a la aorta ascendente. Placas ateromatosas calcificadas a nivel del arco aórtico y aorta descendente. No se observan linfonodos mediastínicos aumentados de tamaño, hay algunos paraesofágicos calcificados. Esqueleto torácico sin lesiones traumáticas ni destructivas.

IMPRESIÓN:
Ateromatosis cálcica coronaria, del arco aórtico y aorta descendente.